Tomografía computada de tórax

Hallazgos:
Vía aérea principal permeable. Dilatación bronquial focal arrosariada en el segmento anterior del lóbulo superior izquierdo. Imágenes cistoídeas en segmento medial del lóbulo inferior izquierdo, que impresiona corresponder a enfisema paraseptal. No se observan imágenes de condensación ni nódulos pulmonares sospechosos. Nódulo subpleural de 3 mm en el lóbulo superior izquierdo (imagen 82), con pequeña calcificación, benigno. Se observan otros pequeños nódulos de hasta 2 mm adosados a las cisuras, uno a derecha (imagen 236) y dos a izquierda (imagen 143 y 148), que impresionan corresponder a linfonodos intrapulmonares. Corazón de tamaño normal. Pericardio sin alteraciones. No se observa derrame pleural. Grandes vasos mediastínicos de calibre y trayecto normales. No se observa linfonodos mediastínicos mayores de 10 mm. Esqueleto torácico sin lesiones destructivas ni infiltrativas. En cortes visibles del abdomen se observan gruesas calcificaciones en bazo de hasta 11 mm.

Impresión diagnóstica:
Pequeños nódulos paracisurales, con aspecto de linfonodos intrapulmonares. Pequeñas bronquiectasias en lóbulo superior izquierdo.